Descripción de hallazgos: Vía aérea principal permeable. No se observa focos de condensación ni nódulos sospechosos. Bandas atelectásicas subsegmentarias en lóbulos inferiores, língula y fina en banda del lóbulo medio, sin cambios. Superficies pleurales y pericardio sin alteraciones. Corazón de tamaño normal. Grandes vasos mediastínicos de trayecto y calibre normales. No se observan adenopatías mediastínicas. Nódulo tiroideo izquierdo hipodenso de 3 mm, sin cambios. Pequeña hernia hiatal por deslizamiento, sin cambios. No se observan lesiones óseas de aspecto agresivo.
Impresión: Sin evidencia de diseminación torácica. Resto sin cambios significativos que consignar.